Informe de TC de tórax

Hallazgos:
Árbol tráqueo-bronquial principal permeable. Grandes vasos mediastínicos de trayecto y calibre normal. Pulmones bien insuflados. Algunas opacidades bibasales, que en prono tienden a desaparecer, compatible con fenómenos hipoventilatorios. Bula de 26 mm basal derecha. No se observa derrame pleural ni signos de neumotórax. No se observa linfonodos mediastínicos aumentados de tamaño. Corazón de tamaño normal. En ventana ósea no se observan signos sugerentes de fractura. En el segmento II - III hepático se observa una imagen ovalada, hipodensa, con 1UH, de 31 x 17 mm, que pudiera corresponder a un quiste.

Impresión diagnóstica:
Examen sin signos de lesión contusa torácica. Lesión hipodensa hepática izquierda, que pudiera corresponder a un quiste, se sugiere complementar estudio con tomografia computada de abdomen con contraste.